TOMOGRAFÍA COMPUTADA DE TÓRAX

DESCRIPCIÓN DE HALLAZGOS:
Árbol tráqueo-bronquial principal permeable. Pulmones adecuadamente insuflados sin imágenes de condensación. Opacidad nodular pulmonar en lóbulo superior izquierdo de 5 mm (imagen 48). Atelectasia subsegmentaria apical derecha. Corazón de tamaño normal. No se observa derrame pericárdico. Grandes vasos mediastínicos de trayecto y calibre normal. Tronco de arteria pulmonar mide 24 mm. No se observan linfonodos mediastínicos aumentados de tamaño. Esqueleto dorsal sin lesiones traumáticas ni infiltrativas evidentes. Espondilosis dorsal. Tiroides de estructura heterogenea.

IMPRESIÓN DIAGNÓSTICA:
Opacidad nodular en el lóbulo superior izquierdo. Se sugiere controlar en tres meses.